Informe de TC de tórax
Hallazgos: Examen técnicamente adecuado, con buena opacificación de la arteria pulmonar y sus ramas. Se identifica un defecto de llene compatible con un tromboembolismo pulmonar de aspecto agudo segmentario basal lateral derecho. Tronco de la arteria pulmonar de 19 mm de diámetro. Cámaras cardiacas de tamaño conservado, con relación VD/VI < 1 con septo interventricular de convexidad derecha. No se observa derrame pericárdico. Grandes vasos mediastínicos sin alteraciones. No se observan linfonodos mediastínicos aumentados de tamaño. Superficies pleurales sin alteraciones. En el aspecto postero del hemidiafragma derecho se aprecia una solución de continuidad de este, determinando un defecto de aproximadamente 15 mm de diámetro, que permite el paso de tejido adiposo abdominal a la cavidad torácica. Árbol traqueo-bronquial principal permeable. Pulmones adecuadamente insuflados, sin imágenes de condensación ni nódulos sospechosos. Discretas atelectasias subsegmentarias en relación a hernia descrita previamente. Esqueleto torácico sin lesiones.
Impresión: Tromboembolismo pulmonar segmentario basal lateral derecho, de aspecto agudo, sin signos de sobrecarga ventricular.